TOMOGRAFÍA COMPUTADA DE TÓRAX
HALLAZGOS: Tráquea y bronquios principales permeables. Cambios postquirúrgicos del lóbulo superior izquierdo, sin cambios. Enfisema pulmonar paraseptal y centrolobulillar, sin cambios significativos.No se observan focos de condensación ni nódulos pulmonares. No se observa derrame pleural ni pericárdico. Grandes vasos mediastínicos de calibre normal. Ateromatosis calcificada en el origen de la arteria subclavia izquierda y en aorta descendente. Corazón de tamaño normal, con ápex hacia derecha, asociado a malformaciones broncovasculares derechas compatibles con síndrome venolobar, sin cambios. No se observan linfonodos mediastínios, hiliares o axilares aumentados de tamaño. No se observan lesiones óseas traumáticas ni infiltrativas. Espondilosis dorsal.
IMPRESIÓN DIAGNÓSTICA: Examen sin evidencia de recidiva de primario conocido. Leve progresión del enfisema paraseptal y centrolobulillar. Ateromatosis aórtica y de vasos supraaórticos. Síndrome venolobar.